HALLAZGOS:
Árbol traqueo-bronquial principal permeable. Pulmones sin imágenes de condensación. Atelectasias subsegmentarias basal izquierda. Persisten los numerosos nódulos pulmonares bilaterales, casi todos han disminuido su tamaño. P ej en nódulo de mayor tamaño en el lóbulo inferior izquierdo que medía 8 mm, mide 6 mm (imagen 88) y un nódulo subpleural basal izquierdo que medía 7,8 mm, mide 5,7 mm. No se observan nuevos nódulos. Superficies pleurales y pericardio sin alteraciones. Corazón de tamaño normal. Grandes vasos mediastínicos de trayecto y calibre normales. No se observan linfonodos mediastínicos aumentados de tamaño. Esqueleto torácico sin lesiones traumáticas ni infiltrativas evidentes.

IMPRESIÓN DIAGNÓSTICA:
Nódulos pulmonares bilaterales compatibles con metástasis, de menor tamaño respecto a estudio previo.